Informe de TC de tórax
Hallazgos: Examen técnicamente adecuado, con buena opacificación del tronco arteria pulmonar y sus ramas. Defecto de llene completo que se asocia a leve aumento de calibre en la rama para el segmento medial del lóbulo medio, compatible con trombo, con discreto paso del medio de contraste distal en fase más tardía. Tronco de la arteria pulmonar de calibre aumentado, mide 33 mm, sin cambios. Dilatación de todas cámaras cardíacas, con adecuada relación VD/VI < a 1. No se observa derrame pericárdico. El resto de los grandes vasos mediastínicos de trayecto calibre normales. Placas de ateroma cálcicas en arco aórtico y arterias coronarias, con un stent en la DA. Ha aparecido engrosamiento intersticial peribronquial y algunos focos de vidrio esmerilado bibasales, asociado a leve engrosamiento septal liso en ápices y ambas bases pulmonares. Persiste sin cambios el foco de relleno alveolar residual del lóbulo superior derecho. No se observan nuevos focos de condensación. Atelectasias subsegmentarias basales derechas. Pequeños nódulos pericisurales izquierdos, sin cambios. Derrame pleural bilateral, moderado a derecha y leve a izquierda, de menor cuantía. Se ha instalado un catéter multipropósito en el receso costofrénico posterior derecho. Múltiples adenopatías mediastínicas bilaterales, supraclaviculares, retrocrurales y paraaórticas, sin cambios. Signos de daño hepático crónico.
Impresión: Tromboembolismo pulmonar segmentario medial del LM, de aspecto no reciente. Cardiomegalia global con algunos signos de sobrecarga derecha ya presentes en estudio previo y sin cambios significativos. Signos de edema pulmonar. Derrame pleural bilateral, mayor a derecha, de menor cuantía. Resto del estudio sin cambios significativos.